Informe de TC de tórax
Antecedentes clínicos: SDRA, cardiooperado, distress respiratorio 5 días de evolución. Se compara con tomografía del 15 de junio de 2017.
Descripción de hallazgos: Vía aérea principal permeable, con tubo traqueal insinuado en bronquio fuente derecho. Han aparecido extensos focos de vidrio esmerilado pulmonares bilaterales, predominantemente perihiliares, sin focos de condensación ni engrosamiento septal significativo. Derrame pleural bilateral leve, de similar cuantía. No se observa neumotórax. Grandes vasos mediastínicos de calibre conservado. Prótesis valvular aórtica y prótesis de raíz aórtica - aorta ascendente. Calcificaciones parietales en troncos supraaórticos. Corazón de tamaño normal. Moderado derrame pericárdico, con densidad líquida. Líquido hiperdenso y cambios de aspecto postquirúrgico en el mediastino anterior, de menor extensión que en examen previo. No se observa colecciones mediastínicas delimitadas. No se observa adenopatías mediastínicas. Alambres de esternotomía bien alineados. No se observa lesiones infiltrativas del esqueleto torácico. Catéter central derecho con extremo distal en vena cava superior. Se ha resuelto el enfisema de partes blandas de la pared torácica.
Impresión: Intubación monobronquial derecha. Vidrio esmerilado difuso bilateral, compatible con diagnóstico de referencia. Moderado derrame pericárdico y leve derrame pleural bilateral. Cambios postquirúrgicos en mediastino anterior.